TC de tórax

Descripción de hallazgos:
Árbol traqueo-bronquial principal permeable. Pulmones adecuadamente insuflados, sin imágenes de condensación ni nódulos. Superficies pleurales y pericardio sin alteraciones. Corazón de tamaño normal. Grandes vasos mediastínicos de trayecto y calibre normales. El tronco de la arteria pulmonar mide 25mm. No se observan linfonodos mediastínicos aumentados de tamaño. Imagen hipodensa, multiloculada, de bordes escleróticos de 14 mm en el cuerpo vertebral de T10, de aspecto no agresivo.

Impresión diagnóstica:
Examen sin hallazgos sugerentes de diseminación secundaria en el tórax.